TC de tórax

Descripción de hallazgos:
Adecuado contraste de arteria pulmonar. Extensos defectos de llene que comprometen la arteria pulmonar derecha, extendiéndose a las ramas lobares, segmentarias y subsegmentarias de todos los lóbulos y defectos de llene en língula y segmentos basales del lóbulo inferior izquierdo, con extensión a ramas subsegmentarias compatibles con trombos. El tronco de la arteria pulmonar mide 22 mm. Ventrículo derecho aumentado de tamaño, con un relación VD / VI mayor a 1. Aorta torácica permeable y de calibre normal. Linfonodos mediastínicos prevasculares y paratraqueales bilaterales levemente aumentados de tamaño. Vía aérea principal permeable. Focos de condensación que comprometen la periferia del lóbulo inferior derecho y gran parte del lóbulo inferior izquierdo, este último con áreas de menor densidad en su espesor. Moderado derrame pleural izquierdo, de mayor cuantía que en examen previo y derrame laminar a derecha de reciente aparición. No se observa neumotórax. Nódulos pulmonares bilaterales de hasta 4 mm. Moderada cantidad de líquido peritoneal en los segmentos visibles del abdomen asociados a engrosamiento peritoneal y del omento. Enfisema de las partes blandas de la pared torácica anterior izquierda. Reservorio de quimioterapia en pared torácica anterior izquierda con catéter con extremo en vena cava superior.

Impresión:
Extenso tromboembolismo pulmonar central y periférico bilateral asociado a signos de sobrecarga ventricular derecha. Focos de condensación de los lóbulos inferiores, a izquierda con áreas hipodensas que pueden corresponder a infarto. Derrame pleural laminar a derecha y moderado a izquierda. Nódulos pulmonares bilaterales de naturaleza indeterminada. Linfonodos mediastínicos levemente aumentados de tamaño. Signos de carcinomatosis peritoneal.